TC de tórax

Descripción de hallazgos:
Todas lesiones pulmonares visualizadas en estudio previo han aumentado de tamaño. Por ejemplo un nódulo que se ubica en el lóbulo superior derecho que media 8 mm actualmente mide 1,3. Un nódulo contactando con el mediastino superior en el lado izquierdo que media 3,8 cm actualmente mide 8,4. El nódulo ubicado en el segmento lingular inferior que media 2,5 cm, actualmente corresponde a una masa de 6,5 cm. En la región inferior derecha los nódulos constituyen actualmente masas confluentes que se asocian a derrame pleural y condensación en el lóbulo inferior y lóbulo medio, por lo que estas lesiones son parcialmente comparables con el estudio anterior. El derrame derecho se observa tabicado, distribuido principalmentre en la región posterior y lateral del torax. Leve a moderado derrame pleural izquierdo. Grandes vasos de calibre normal. Corazón de tamaño normal. Las cavidades cardiacas son parcialmente evaluables.

Impresión:
Osteosarcoma de fémur izquierdo. Aumento de tamaño de los nódulos y masas pulmonares al comparar con estudio previo. Moderado derrame pleural bilateral mayor a derecha.